HALLAZGOS:
Se logra adecuado contraste de la arteria pulmonar y sus ramas principales. Defecto de llene lineal en el origen de la arteria basal lateral del lobulo inferior izquierdo y en el origen de los segmentos basales del lobulo inferior derecho. El tronco de la arteria pulmonar es de calibre normal, mide 20 mm. Corazón aumentado de tamaño, con una relación ventrículo derecho- ventrículo izquierdo menor a 1. Grandes vasos mediastínicos de trayecto y calibre normales, con placa de ateroma calcificadas en la aorta, troncos supraaórticos y arterias coronarias. No se observa linfonodos mediastínicos aumentados de tamaño. No se identifica focos de consolidación. Múltiples nódulos de distribución al azar en ambos campos pulmonares, los mayores de aproximadamente 7 mm. Atelectasias lineales en el lóbulo medio, língula y lóbulo inferior izquierdo. Leve engrosamiento septal en el lobulo inferior izquierdo. Aplastamiento vertebral del cuerpo vertebral T9. Dilatación de la vía biliar extrahepática, mide hasta 10 mm a nivel del hepatocolédoco.

IMPRESIÓN:
Defectos de llene lineal en ramas arteriales mencionadas, compatible con trombos en resolución. Nódulos pulmonares bilaterales de distribución al azar sugerentes de implantes secundarios. Fractura por aplastamiento de T9, que puede corresponder a fractura metastásica Cardiomegalia. Ateromatosis cálcica de aorta, tronco supraaórticos y arterias coronarias. Dilatación de la vía biliar extrahepática.